TC DE TÓRAX
DESCRIPCIÓN DE HALLAZGOS: Se logra adecuado contraste a nivel de arteria pulmonar y ramas segmentarias. Se observa defectos de llene sugerentes de trombos en arterias para segmentos apical de LSD y anterior de LSI. Arteria pulmonar a nivel de la bifurcación de calibre normal. Cámaras cardiacas de tamaño normal, sin desviación de septo y con relación VD/VI menor a 1. Árbol tráqueo-bronquial principal permeable. Grandes vasos mediastínicos de trayecto y calibre normal. Opacidades parcheadas en vidrio esmerilado, más acentuadas en língula y LM, algo mayores a examen previo, al igual que las condensaciones atelectásicas basales.Persisten algunos focos de árbol en brote, sugerentes de patología de vía aérea pequeña. Derrame pleural bilateral, que ha aumentado principalmente derecha, respecto a estudio previo. Fracturas de cuarto a noveno arco costales anteriores izquierdos, sin cambios
IMPRESIÓN: Tromboembolismo pulmonar segmentario bilateral.